HALLAZGOS: Árbol traqueo-bronquial principal permeable. No se observan focos condensación. Pequeño nódulo de 3 mm en lóbulo superior izquierdo (imagen 119), no visualizado en estudio previo de 2015. Corazón de tamaño normal. Superficies pleurales y pericardio sin alteraciones. Grandes vasos mediastínicos de trayecto y calibre normales. No se observan linfonodos mediastínicos aumentados de tamaño. Prótesis metálica humeral izquierda parcialmente visualizada. No se observan lesiones óseas agresivas evidentes en esqueleto torácico.
IMPRESIÓN: Pequeño nódulo pulmonar izquierdo, indeterminado.